Antecedentes:
Esplenectomía + resección de cola de páncreas, sospecha de colección.

Descripción de hallazgos:
Vía aérea principal permeable. Divertículo traqueal lateral derecho. No se observa focos de condensación ni nódulos pulmonares sospechosos. Pequeño quiste pulmonar aislado en el lóbulo medio. Atelectasia parcial del lóbulo inferior izquierdo y bandas atelectásicas basales derechas. Leve derrame pleural izquierdo. No se observa neumotórax. Grandes vasos mediastínicos permeables y de calibre normal. Calcificaciones parietales aórticas. Catéter yugular derecho con extremo distal en vena cava superior. Corazón de tamaño normal, no se observa derrame pericárdico. No se observa adenopatías mediastínicas. Esqueleto torácico sin lesiones destructivas.

Impresión:
Atelectasia parcial del lóbulo inferior izquierdo. Leve derrame pleural izquierdo. Ateromatosis aórtica.